TC de tórax

Descripción de hallazgos:
Árbol traqueo-bronquial principal permeable. Pulmones sin imágenes de condensación. Atelectasia subsegmentaria de la língula y banda parenquimatosa en segmento medial del LM de aspecto cicatricial. No se observan nódulos mayores a 4 mm. Nódulos de 4 mm en el segmento superior del LID (imagen 44) y en el segmento anterior del LSD (imagen 42). Superficies pleurales y pericardio sin alteraciones. Corazón de tamaño normal. La aorta ascendente mide 40 mm. No se observan placas calcificadas en la aorta ascendente. Escasas placas calcificadas en el arco aórtico y aorta descendente. Calcificación de la válvula aórtica y de arterias coronarias. No se observan linfonodos mediastínicos aumentados de tamaño. Esqueleto torácico sin lesiones traumáticas ni infiltrativas evidentes. Hernia hiatal con ascenso del fondo gástrico al tórax.

Impresión:
Signos de valvulopatía aórtica. Leve dilatación de la aorta ascendente. Ateromatosis aórtica y coronaria . Hernia hiatal.